Informe de TC de tórax

Hallazgos:
Tubo endotraqueal posición adecuada. Línea venosa yugular derecha con su extremo distal en vena cava superior. Diminución de tamaño de la colección mediastínica anterior. Drenaje pleural derecho en situación paramediastínica anterior. Extenso derrame pleural derecho encapsulado en situación posterior y medial, sin relación con el drenaje antes mencionado. Escasas burbujas de gas en cavidad pleural derecha. Derrame pleural izquierdo de leve moderada cuantía, también con algunos lóculo los en el sector superior y posterior. Foco de condensación en ambos lóbulos inferiores y fenómenos de atelectasia pasiva en relación a las zonas de derrame encapsulado .

Impresión diagnóstica:
Diminución de la colección mediastínica anterior. Derrame pleural encapsulado bilateral, mayor a derecha.